TC de tórax

Hallazgos:
Vía aérea principal permeable. No hay focos de condensación ni nódulos sospechosos. Tenues focos centrolobulillares agrupados en el lóbulo inferior izquierdo con aspecto de bronquiolitis. Superficies pleurales lisas. No hay derrame pleural. Corazón de tamaño normal. Calcificaciones severas de arterias coronarias. Grandes vasos del mediastino de calibre normal. Ateromatosis aórtica cálcica. Linfonodos mediastínicos de tamaño normal. No hay lesiones traumáticas ni destructivas en el esqueleto torácico.

Impresión diagnóstica:
Ateromatosis cálcica aorto coronaria. Tenues focos de bronquiolitis en lóbulo inferior izquierdo.